Hallazgos: Arbol traqueobronquial principal permeable. Derrame pleural izquierdo de leve a moderada cuantía. No se observa foco de condensación. Las estructuras vasculares mediastínicas no presentan alteraciones salvo algunas placas ateromatosas aórticas. Cámaras cardíacas de tamaño normal. No se observa derrame pericárdico.